TC de tórax
Hallazgos: Persisten nódulos de 3 y 5 mm en segmentos anterior del lóbulo superior derecho, y nódulo de 5 mm en segmento superior del lóbulo inferior derecho, que no han variado respecto del control tomográfico previo. No se han agregado otras lesiones nodulares ni áreas de condensación. Tráquea y bronquios de calibre normal, permeables. No hay evidencias de derrame pleural. Corazón de tamaño normal con aumento del grosor de las paredes del ventrículo izquierdo. Arteria pulmonar de calibre normal. Persiste dilatación de la aorta descendente proximal de 38 mm, asociada a ateromatosis parcialmente calcificada. No se identifica adenopatías mediastínicas ni axilares. Cambios degenerativos de la columna dorsal. No se observa lesiones óseas destructivas. Lesión quística cortical renal izquierda, sin cambios.
Impresión: Pequeños nódulos pulmonares derechos de naturaleza indeterminada, que no han variado respecto del control tomográfico previo. Ateromatosis aórtica. Dilatación de aorta descendente proximal. Hipertrofia ventricular izquierda.